DESCRIPCIÓN DE HALLAZGOS: Examen técnicamente adecuado, con buena opacificación de la arteria pulmonar y sus ramas. No se observan defectos de llene en el árbol arterial pulmonar compatibles con trombos. Tronco de la arteria pulmonar de 22 mm de diámetro. Cámaras cardiacas de tamaño conservado, con relación VD/VI < 1. Pericardio sin derrame. Grandes vasos mediastínicos sin alteraciones. No se observa linfonodos mediastínicos aumentados de tamaño. Superficies pleurales sin alteraciones. Árbol traqueo-bronquial principal permeable. Pulmones sin imágenes de condensación ni nódulos mayores a 4 mm. Densidades lineales de aspecto residual en el lóbulo superior derecho. Escasas imágenes de enfisema centrolobulillar en lobulos superiores. Esqueleto torácico sin lesiones traumáticas ni infiltrativas evidentes.
IMPRESIÓN DIAGNÓSTICA: Examen sin evidencias de tromboembolismo pulmonar. Enfisema centrolobulillar leve